Tomografía computada de tórax
Hallazgos: Grandes vasos mediastínicos de trayecto y calibre normales, sin extravasación de contraste. Arteria pulmonar a nivel de la bifurcación de calibre normal. No se observan defectos de llenado sugerentes de trombos. Cámaras cardiacas de tamaño normal, sin desviación de septo y con relación VD/VI menor a 1. Árbol tráqueo-bronquial principal permeable. Pulmones bien insuflados, sin imágenes de condensación ni nódulos. No se observa derrame pleural. No se observa linfonodos mediastínicos aumentados de tamaño. Caja toráxica sin fracturas .
Impresión: Examen sin hallazgos de significado patológico